Informe de TC de tórax

Hallazgos:
Adecuada opacificación del tronco y las ramas de la arteria pulmonar hasta la división subsegmentaria. No se observan defectos de llene luminales sugerentes de trombo. Calibre del tronco de la arteria pulmonar alcanza 2,8 cm. Cámaras cardiacas de tamaño adecuado, con relación VD/VI menor a 1. Grandes vasos mediastínicos de calibre y trayecto normales. Árbol tráqueo-bronquial principal permeable. Pulmones hipoinsuflados, sin nódulos. Atelectasia bilateral de los segmentos basales. Derrame pleural de moderada cuantía a derecha y leve a izquierda. No se observa linfonodos mediastínicos aumentados de tamaño. Discreto aumento de la atenuación del tejido adiposo del mediastino superior con pequeñas burbujas de gas en las partes blandas cervicales. No se observan colecciones ni focos de osteolisis.

Impresión diagnóstica:
Examen negativo para TEP. Derrame pleural y atelectasias pasivas bilaterales Cambios posquirúrgicos del mediastino según lo descrito.